TOMOGRAFÍA COMPUTADA DE TÓRAX
HALLAZGOS: Árbol traqueo-bronquial principal permeable, con leve engrosamiento de las paredes bronquiales y algunas imágenes de impactación mucosa periféricas. Pulmones sin imágenes de condensación ni nódulos sospechosos. Opacidad en vidrio esmerilado mal delimitada en el segmento basal anteromedial del lóbulo inferior izquierdo, en situación periférica. Superficies pleurales y pericárdica sin alteraciones. Corazón de tamaño normal. Grandes vasos mediastínicos de trayecto y calibre normales. Arterias bronquiales de calibre normal. Algunas placas ateromatosas hipodensas en la aorta descendente. No se observa linfonodos mediastínicos aumentados de tamaño. Esqueleto torácico sin lesiones traumáticas ni infiltrativas evidentes. Imagen quística homogénea en el mediastino posterior, adyacente al tercio medio derecho del esófago torácico y detrás de la aurícula izquierda, de aproximadamente 25 mm, sin alteraciones del tejido adiposo circundante. Disminución de la densidad hepática en forma difusa.
IMPRESIÓN DIAGNÓSTICA: Foco de vidrio esmerilado en el lóbulo inferior izquierdo, inespecífico. Lesión quística del mediastino posterior, que puede corresponder a un quiste de duplicación. Esteatosis hepática.